TC de tórax

Hallazgos:
Examen limitado por artefacto de movimiento respiratorio. Vía aérea principal permeable. No se observa focos de condensación ni nódulos de carácter sospechoso. Leve derrame pleural bilateral, mayor a izquierda, con atelectasia parcial de los lóbulos inferiores. No se observa neumotórax. Grandes vasos mediastínicos permeables y de calibre conservado. Placas de ateroma parcialmente calcificadas parietales aórticas y en los troncos supraaórticos, estos últimos elongados. Corazón aumentado de tamaño, por severa dilatación de las aurículas. Calcificación del anillo mitral. No se observa derrame pericárdico. Glándula tiroides heterogénea, con nódulos bilaterales. Linfonodos mediastínicos normales. No se observa lesiones óseas de aspecto agresivo. Acentuados cambios degenerativos glenohumerales bilaterales y en columna vertebral. Atrofia muscular en la cintura escapular derecha.

Impresión:
Leve derrame pleural bilateral. Dilatación biauricular. Ateromatosis coronaria. Nódulos tiroideos.